TC de tórax

Hallazgos:
Árbol traqueo-bronquial principal permeable. Secreciones bronquiales. Cambios secundarios a cirugía de tiroides y traqueostomía supraclavicular anterior. Imagen de partes blandas que rodea la traquea, sin observarse una masa definida. Esófago sin alteraciones evidentes, sin embargo en la región cervical se pierde la definición de sus límites y se confunde con la imagen de partes blandas descrita de la zona. Elementos metálicos de fijación en cuerpos vertebrales cervicales. Pulmones adecuadamente insuflados, sin imágenes de condensación. Opacidades nodulares y nódulos bilaterales, en gran número con atenuación en vidrio esmerilado. El mayor de ellos alcanza los 7 mm y se ubica en el segmento superior del LID. Superficies pleurales y pericardio sin alteraciones. Corazón de tamaño normal. Leve derrame pericárdico. Grandes vasos mediastínicos de trayecto y calibre normales. El tronco de la arteria pulmonar mide 26mm. No se observan linfonodos mediastínicos aumentados de tamaño. Esclerosis del cuerpo vertebral de T1 y T2

Impresión diagnóstica:
Traqueostomía. Nódulos y opacidades nodulares pulmonares bilaterales, con mayor probabilidad de origen inflamatorio. Se sugiere control.